Tomografía computada de tórax
Descripción de hallazgos: Protésis de aorta ascendente en su porción tubular. Pequeña saliente del perfíl en la región media que corresponder a un by-pass aorto ascendente-carotideo no funcionante. Flap de disección aórtica que se extiende desde el origen del cayado hasta los segmentos visibles de las ramas iliacas, comprometiendo el origen de la arteria subclavia izquierda, asi como también el tercio proximal de la arteria renal izquierda. El tronco braquiocefalico derecho y ramas abdominales nacen del lumen verdadero. La carótida común izquierda en su origen está trombosada. Presencia a nivel del segmento distal de la carótida común de un by-pass carotido-carotideo derecha-izquierda retroesofagico permeable. Ateromatosis calcificada de aorta abdominal infrarrenal y sus ramas coronarias. Las media de la aorta se las siguientes: Cayado aórtico: 40 mm. Aorta descendente proximal: 35 mm. Aorta abdominal suprarrenal: 30 mm. Aorta infrarrenal: 22 mm. Tronco de la arteria pulmonar de 31 mm de diámetro. Restantes vasos mediastínicos de trayecto y calibre normales. Corazón de tamaño normal. Hipertrofia concéntrica del VI. Discreto engrosamiento y realce del pericardio asociado a presencia de derrame de severa cuantía, que alcanza un espesor de 56 mm a nivel de la pared libre del VI. Dilatación de las venas cavas, particularmente la inferior. Clips quirúrgicos a nivel del receso aórtico superior anterior y cables de estimulación epicárdicos abandonados. No se observan linfonodos mediastínicos aumentados de tamaño. Aumento de atenuación del tejido adiposo mediastínicos. Presencia de tres tubos de drenaje mediastinico anteriores, con salida subxifoidea. Árbol traqueo-bronquial principal permeable. Atelectasia de los segmentos anterior del LM, basales posterior y lateral del LID, y basales medial y posterior del LII. Derrame pleural bilateral de leve cuantía. Edema periportal y parietal de la vesicula biliar. Trombo parcialmente oclusivo en la arteria renal izquierda. Liquido libre en fondo de sacos pelvianos de leve cuantía. Pequeña colección subcutánea inguinal izquierda de 19 mm. Cambios postquirúrgicos de estereotomía, con suturas metálicas continuas. Pequeña colección superior adyacente al manubrio esternal.
Impresión diagnóstica: Disección aortica tipo A operada. Prótesis de aorta ascendente permeable. Oclusión de carótida común izquierda. By pass carótideo permeable. Trombo en arteria renal izquierda parcialmente oclusivo. Severo derrame pericárdico, con algunos signos que sugieren restricción al llenado ventricular. Atelectasias segmentarias bilaterales. Leve derrame pleural y ascitis. Colección subcutánea inguinal izquierda.